Tomografía computada de tórax

Descripción de hallazgos:
Vía aérea principal permeable. Mínimas dilataciones bronquiolares en lóbulos inferiores y lóbulo superior derecho. No se observa condensación. Tenues engrosamientos pleurales focales con tenue retículo asociado con algunas bronquiolectasias y signos de disminución de volumen en los segmentos apical y anterior del LSD y en el segmento medial del lóbulo medio. Nódulo pulmonar de 3 mm en el segmento lateral del LM, sin cambios (imagen 138). No se observa nuevos nódulos pulmonares. Mínimo enfisema paraseptal en ambos lóbulos superiores, sin variaciones. No se observa derrame pleural. Corazón de tamaño normal. Grandes vasos mediastínicos de calibre y trayecto normales. Placas de ateroma parcialmente calcificadas en la aorta descendente. No se observa linfonodos aumentados de tamaño. Signos de mastectomía derecha. Esqueleto torácico sin lesiones infiltrativas o traumáticas. Pequeña discontinuidad de la cortical externa del quinto arco costal anterior derecho.

Impresión:
Cambios post actínicos en LSD y LM. Pequeño nódulo pulmonar en LM sin cambios. Pequeña discontinuidad cortical costal anterior derecha, que puede ser secundaria a radioterapia.